TOMOGRAFÍA COMPUTADA DE TÓRAX

DESCRIPCIÓN DE HALLAZGOS:
Examen técnicamente adecuado, con adecuada opacificación de la arteria pulmonar y sus ramas. No se observan defectos de llene en el árbol arterial pulmonar compatibles con trombos. Tronco de la arteria pulmonar de 24 mm de diámetro. Corazón aumentado de tamaño. Relación VD/VI < 1. No se observa engrosamiento ni derrame pericárdico. Grandes vasos mediastínicos sin alteraciones. Algunas adenopatías subcarinales de hasta 11 mm. Árbol traqueo-bronquial principal permeable. Moderado neumomediastino que se extiende desde la región cervical baja comprometiendo la región paratraqueal y llegando a la altura del atrio izquierdo. Pulmones poco insuflados. Opacidades reticulares difusos, parcialmente confluentes hacia los lóbulos superiores y ambas bases configurando pequeños focos de condensación, de predominio subpleural y peribronquial, asociado a la presencia de bronquiectasias y bronquiolectasias por tracción con predominio basal. Existen algunas pequeñas áreas de panalización, sin un claro gradiente apico-basal. También existen algunas áreas de atrapamiento aéreo hacia las bases. No se observa derrame pleural ni neumotórax. Esqueleto torácico sin evidencia lesión ósea traumática ni destructiva.

IMPRESIÓN:
Examen sin evidencia de trombo embolismo pulmonar. Enfermedad pulmonar difusa fibrótica, inconsistente con patrón UIP. Moderado neumomediastino. Cardiomegalia.